Informe de TC de tórax
Hallazgos: Arbol traqueo-bronquial principal permeable. Imagen nodular en bronquio subsegmentario rama del posterior del LSD, con bronquiectasias varicosas a distal. Pulmones regularmente insuflados. Se identifican opacidades reticulares de predominio hacia la periferia, asociado a bronquiectasias y bronquiolectasias por tracción y escasa panalización, con gradiente ápico-basal. No se identifican nódulos pulmonares mayores a 5 mm. Superficies pleurales sin alteraciones. Corazón de tamaño normal. Pericardio sin alteraciones. Grandes vasos mediastínicos de trayecto y calibre conservado. Placas de ateroma calcificadas en el arco aórtico, anillo valvular aórtico y coronarias. No se identifican linfonodos mediastínicos aumentados de tamaño. Cambios degenerativos de la columna dorsal.
Impresión diagnóstica: Enfermedad pulmonar intersticial difusa fibrosante, patrón consistente con UIP. Imagen nodular endobronquial distal en LSD, con bronquiectasias regionales asociadas. Ateromatosis cálcica aórtica, anillo valvular aórtico y coronarias.